Tomografía computada de tórax

Hallazgos:
Árbol traqueo-bronquial principal permeable. Engrosamiento difuso de las paredes bronquiales, mayor en los lóbulos superiores. Pequeños nódulos periféricos en los lóbulos superiores y en los segmentos superiores de los lóbulos inferiores, que impresionan en relación a los bronquiolos distales. No se observa focos de condensación. Nódulo calcificado de 6 mm en lóbulo medio, benigno. No se observa nódulos sospechosos. Superficies pleurales y pericardio sin alteraciones. Corazón de tamaño normal. Grandes vasos mediastínicos de trayecto y calibre normales. Linfonodos hiliares derechos calcificados. No se observa linfonodos mediastínicos aumentados de tamaño. Esqueleto torácico sin lesiones traumáticas ni infiltrativas evidentes. Nódulo hipodenso con una calcificación excéntrica en el lóbulo tiroideo izquierdo de 11 mm. Leve disminución de densidad difusa del hígado compatible con esteatosis.

Impresión:
Los hallazgos descritos en los lóbulos superiores son sugerentes de compromiso inflamatorio de la vía aérea pequeña. Nódulo tiroideo izquierdo.